TC DE TÓRAX

DESCRIPCIÓN DE HALLAZGOS:
Aorta torácica de calibre normal, permeable. Arteria bronquial derecha de calibre normal, la izquierda no visualizada. Tronco de la arteria pulmonar de 25 mm de diámetro. No se observa defectos de llene en el árbol arterial pulmonar sugerentes de trombos. No se observa dilataciones aneurismáticas, flap de disección ni malformaciones vasculares. Tampoco se evidencia signos de extravasación activa del medio de contraste. Corazón de tamaño normal, con relación VD/VI < 1. Las múltiples metástasis en ambos campos pulmonares mantienen similar tamaño y número, algunas de ellas se han cavitado. Han aparecido discretas imágenes de relleno alveolar en el lóbulo inferior derecho. Engrosamiento irregular y nodular de la pleura derecha, asociado a mayor cuantía del derrame pleural a este lado. Bandas atelectásicas bilaterales. No se demostró adenopatías mediastínicas. Reservorio de quimioterapia en la región supraclavicular izquierda, con extremo distal de su catéter en la vena intercostal superior izquierda. Esqueleto torácico sin lesiones infiltrativas.

IMPRESIÓN:
AngioTC de tórax sin evidencias de tromboembolismo.. Leve mayor cuantía del derrame pleural izquierdo. Metástasis pulmonares conocidas sin cambios significativos. Catéter de QT con extremo distal en la vena intercostal superior izquierda.